TC de tórax
Descripción de hallazgos: Examen técnicamente adecuado, con buena opacificación de la arteria pulmonar y sus ramas. No se observan evidentes defectos de llene en el árbol arterial pulmonar compatibles con trombos. Tronco de la arteria pulmonar de 35 mm de diámetro. Relación VD/VI mayor a 1. Grandes vasos mediastínicos sin alteraciones. Corazón de tamaño normal. No se observan linfonodos mediastínicos aumentados de tamaño. Superficies pleurales y pericardio sin alteraciones. Árbol traqueo-bronquial principal permeable. Pulmones adecuadamente insuflados, sin imágenes de nódulos. Focos de condensación atelectásicos en ambos lóbulos inferiores, mayor a izquierda. Esqueleto torácico sin lesiones. Sonda enteral en esófago con extremo distal en estómago. Incidentalmente se observan asas de intestino delgado dilatadas en rango patólógico, hasta 33 mm.
Impresión: Examen sin evidencias de tromboembolismo pulmonar. Signos de hipertensión pulmonar. Atelectasias bibasales. Dilatación patológica de asas de intestino delgado en los segmentos visibles.